INFORME DE TC DE TÓRAX

DESCRIPCIÓN DE HALLAZGOS:
Arbol tráqueo bronquial principal permeable. En el parénquima pulmonar persiste un nódulo plano subpleural de 7 mm. en el lóbulo medio y otro nódulo de iguales características que actualmente mide 4 mm. y se ubica en el segmento superior del lóbulo inferior izquierdo. Persiste lesión quística de lóbulo inferior izquierdo. Los nódulos de menor tamaño también descritos en estudios previos no han variado significativamente. Pequeñas bronquiectasias en el lóbulo medio con impactación mucosa. No observo derrame pleural. Calcificaciones de la aorta y las arterias coronales sin cambios. Esófago torácico de características normales. No hay adenopatías mediastínicas, y varios linfonodos parcialmente calcificación de ubicación paratraqueal inferior subcarinales.

IMPRESIÓN:
Control de nódulos pulmonares estables respecto a estudio previo, de aspecto benigno. Ateromatosis aorto coronaria.